TC de tórax
Hallazgos: Se compara con tomografías de febrero. Pulmones disminuidos de volumen. Se observa disminución de las densidades en vidrio esmerilados y reticulares intralobulillares que comprometían ambos pulmones, siendo esto más evidente en los lóbulos superiores. En el lóbulo medio y en segmentos basales de los lóbulos inferiores se observa bandas atelectásicas con agrupación de estructuras bronquiales dilatadas en forma arrosariada, sugerentes de atelectasias cicatriciales. Persisten también en los lobulos inferiores algunas zonas de retículo intralobulillar centrales y periféricas, con discreta dilatación de estructuras bronquiolares, lo que sugiere también algún grado de fibrosis. No se observa derrame pleural. Cámaras cardíacas de tamaño normal. El tronco de la arteria pulmonar se observa de calibre dentro de rangos normales (en límite normal superior). Calcificaciones en las paredes aórticas. No se observa linfonodos mediastínicos aumentados de tamaño. Calcificaciones en arterias coronarias.